Informe de TC de tórax
Descripción de hallazgos: Tráquea y bronquios principales permeables, de calibre normal. Parénquima pulmonar sin focos de condensación. Enfisema centrolubular y paraseptal bilateral de predominio apical. Nódulo pulmonar de aspecto indeterminado de 3 mm en lóbulo inferior derecho, sin cambios respecto a estudio previo. Nódulo calcificado de 3 mm en lóbulo medio. No se observa derrame pleural. Grandes vasos de trayecto normal. Calcificaciones parietales en arco aórtico. La aorta ascendente mide 33 mm de diámetro, y la descendente 25 mm. El tronco de la arteria pulmonar mide 22 mm. Corazón de tamaño normal. Pericardio sin alteraciones. Linfonodos hiliares y parietales normales. Placas pleurales bilaterales. Espondilosis.
Impresión: Enfisema paraseptal y centrolobular apical bilateral. Nódulo pulmonar de 3 mm. estable, mas probablemente benigno. Placas pleurales bilaterales.